TC de tórax

Hallazgos:
Aorta torácica de calibre aumentado a nivel de la raíz aortica, porción ascendente y arco aórtico. Medidas de la aorta: Segmento Medida (mm) Anillo valvular aórtico 30 Porción sinusal 54 Unión sino-tubular 50 Aorta ascendente proximal 50 Aorta ascendente distal 42 Arco aórtico 28 Aorta descendente 29 Aorta infradiafragmática 27 Aorta a la altura de las arterias renales 25 Tronco de la arteria pulmonar de 28 mm de diámetro. Corazón aumentado de tamaño a expensas de VI. Calcificación severa de arterias coronarias. Linfonodos mediastínicos de tamaño normal. Superficies pleurales y pericardio sin alteraciones. Árbol traqueo-bronquial principal permeable. Pulmones adecuadamente insuflados, sin imágenes de condensación ni nódulos sospechosas. Esqueleto torácico sin lesiones.

Impresión diagnóstica:
Dilatación aneurismática de la aorta torácica en la raíz aórtica y porción ascendente. Ateromatosis cálcica de arterias coronarias.